TC de tórax
Hallazgos: Importante disminución de volumen del lóbulo superior derecho, con dilatacion quistica y varicosa de estructuras bronquiales agrupadas. Hiperinflación compensatoria de los restantes lóbulos del pulmón derecho donde también se observa bronquiectasias cilíndricas, quísticas y varicosas, con impactación mucosa de vía aérea pequeña y atenuación en mosaico de perfusión posiblemente secundario a bronquiolitis constrictiva. En el pulmón izquierdo se observa algunas bronquiectasias cilíndricas en ambos lóbulos y una bronquiectasia quistica aislada en el segmento apicoposterior del lobulo superior derecho, con escaso mosaico de perfusión. Nódulos calcificados en ambos pulmones, los dos de mayor tamaño en el lóbulo superior derecho. Tronco de la arteria pulmonar de calibre normal. Escasas placas calcificadas en las paredes aorticas.
Impresión: Atelectasia cicatricial del lóbulo superior derecho. Bronquiectasias bilaterales y signos de bronquiolitis constrictiva.